TC de tórax

Hallazgos:
Árbol traqueo-bronquial principal permeable. Moderado derrame pleural derecho con signos de organización, el cual determina atelectasias pasivas en el lóbulo medio e inferior ipsilateral de morfología redonda. Mínima atelectasia en el lóbulo superior. Engrosamiento pleural difuso derecho con realce al medio de contraste y adenopatías parietales en el tejido adiposo extrapleural. Algunos nódulos calcificados subpleurales. Corazón de tamaño normal. Leve derrame pericárdico. Grandes vasos mediastínicos de trayecto y calibre normales. Adenopatías cervicales bajas, paratraqueales superior e inferior, de hasta 12 mm. Cambios degenerativos de la columna dorsal. Lesión focal hepática de aspecto quístico. Cambios postquirúrgicos en pared torácica anterior derecha.

Impresión:
Moderado derrame pleural derecho con signos de organización. Atelectasia redonda en el lóbulo inferior derecho y lóbulo medio. Adenopatías cervicales bajas, paratraqueales y parietales derechas. Leve derrame pericárdico.